INFORME DE TC DE TÓRAX

HALLAZGOS:
Arbol tráqueo bronquial principal permeable. Lobectomía del lóbulo superior izquierdo. Lesiones cicatriciales en el lobulo superior derecho asociadas a bronquiectasias por tracción. Densidades reticulares con bronquioloectasias por traccion y areas de enfisema asociado en el lobulo inferior izquierdo.. Opacidades en vidrio esmerilado en mosaico, distribuidas en forma difusa, con disminución del calibre de los vasos sanguineos en las áreas de menor densidad. Corazón aumentado de tamaño. Aumento de calibre del tronco de la arteria pulmonar, que mide aproximadamente 4 cm. Aorta y vena cava superior permeable. No se observan adenopatías mediastínicas. No se observa derrame pleural ni neumotórax. Ateromatosis cálcica aórtica. Disminución de volumen del hemitórax izquierdo, con signos. Hernia diafragmática posterior derecha con contenido adiposo.

IMPRESIÓN:
Patrón de atenuación en mosaico en ambos pulmones asociado a signos de hipertensión pulmonar. Considerar la posibilidad de TEP crónico. Lesiones residuales en lobulo superior derecho y lobulo inferior izquierdo. Cardiomegalia. Ateromatosis cálcica aórtica.